Tomografía computada de tórax

Antecedentes clínicos:
Nódulos pulmonares. Control. Se compara con tomografía de junio de 2016.

Hallazgos:
Tráquea y bronquios permeables. No se observan focos de condensación. Persisten las opacidades reticulares sin variaciones. Persisten los nódulos pulmonares bilaterales sin cambios de morfología ni tamaño, el de mayor tamaño subpleural ubicado en el lóbulo inferior izquierdo, de 6 mm. No han aparecido otros nódulos. No se observa derrame a engrosamiento pleural. Dilatación de aorta ascendente, sin cambios. Tronco de la arteria pulmonar de calibre normal. Corazón de tamaño normal. No se observan adenopatías hiliares o mediastínicas.

Impresión:
Nódulos pulmonares sin cambios al comparar con estudio anterior.